Informe de TC de tórax

Hallazgos:
Árbol traqueo-bronquial principal permeable. Pulmones sin imágenes de condensación ni nódulos, con pequeñas bandas atelectásicas subsegmentarias basal posterior derecha, lingular y en lóbulo medio. Superficies pleurales sin alteraciones. Discreto engrosamiento pericárdico anterior, sin derrame. Corazón de tamaño normal. Grandes vasos mediastínicos de trayecto y calibre normales. Ateromatosis cálcica de arterias coronarias El tronco de la arteria pulmonar mide 22mm de diámetro. No se observan linfonodos mediastínicos aumentados de tamaño. Cambios post quirúrgicos de resección del segmento inferior del esternón.

Impresión:
Examen sin evidencia de recidiva o diseminación torácica de primario conocido.